Tomografía computada de tórax

Hallazgos:
Árbol traqueo bronquial principal permeable. Pulmones adecuadamente insuflados. En el segmento anterior del lóbulo superior izquierdo, se observa un nódulo sólido de 19 mm, espiculado, con dos pequeños nódulos adyacentes menores a 5 mm. No se observan otros nódulos pulmonares mayores a 2 mm. Pequeñas bandas atelectásicas subsegmentarias en lóbulo medio y língula. Superficies pleurales sin alteraciones. Leve derrame pericárdico. Se observan defectos de llenes compatibles con trombos en la rama interlobar derecha, ramas segmentarias y subsegmentarias del lóbulo inferior derecho, ramas subsegmentarias del lóbulo superior derecho, lóbulo medio y lóbulo inferior izquierdo. Corazón de tamaño levemente aumentado. Relación VD/VI menor a 1. Tronco de la arteria pulmonar de calibre normal. Grandes vasos mediastínicos de calibre y trayecto habitual. Algunas placas ateromatosas calcificadas en coronarias. Se observan linfonodos mediastínicos aumentados en número de hasta 10 mm, paratraqueales superiores e inferiores e hiliares derechos. El esqueleto torácico muestra múltiples lesiones líticas, en costillas bilateral y vértebras cervicales y dorsales, la de mayor tamaño en el tercio superior de la escápula con masa de partes blandas asociada, que mide 6 x 5 cm. Hernias diafragmáticas derechas anterior y posterior de contenido adiposo, sin evidencias de complicación.

Impresión:
Nódulo pulmonar izquierdo de aspecto neoplásico. Múltiples lesiones líticas en escápula, costillas y vértebras cervicales y dorsales, compatibles con implantes secundarios. Tromboembolismo pulmonar segmentario y subsegmentario bilateral, sin signos sugerentes de sobrecarga VD. Leve derrame pericárdico. Leve cardiomegalia. Ateromatosis calcificada de coronarias. Hernias diafragmáticas derechas de contenido adiposo.